INFORME DE TC DE TÓRAX
HALLAZGOS: Árbol tráqueo-bronquial principal permeable. Grandes vasos mediastínicos de trayecto normal. Arteria pulmonar a nivel de la bifurcacion mide 32mm. Arco aórtico, aorta descendente y arterias coronarias con calcificaciones parietales. Pulmones bien insuflados, sin imágenes de condensación. Nódulo pulmonar sólido de 6 mm en el segmento lateral del LID, nódulo de 7mm en el segmento posterior del LID y numerosos nódulos pulmonares (al menos 16) entre 2-3 mm de aspecto indeterminado en ambos campos pulmonares. No se observa derrame pleural. No se observan linfonodos mediastínicos aumentados de tamaño. Corazón de tamaño normal.
IMPRESIÓN DIAGNÓSTICA: Pequeños nódulos pulmonares de aspecto indeterminado, el de mayor tamaño de 7 mm. Se sugiere controlar. Aumento de calibre de la arteria pulmonar.